Informe de TC de tórax

Hallazgos:
Árbol traqueo-bronquial principal permeable. Cambios post actínicos en la periferia del lóbulo superior izquierdo. Parénquima pulmonar sin imágenes de condensación ni nódulos sospechosos. No se observa derrame pleural. Pericardio sin alteraciones. Corazón de tamaño conservado. Grandes vasos mediastínicos de trayecto normal. Tronco de la arteria pulmonar mide 29 mm. Como variante anatómica se identifica origen común de la carótida izquierda y el tronco braquiocefálico. Linfonodos mediastínicos y axilares de tamaño conservado. No se observan lesiones óseas traumáticas ni destructivas evidentes. Cambios tratamiento de la mama izquierda, en particular se observa leve disminución del engrosamiento del plano dermo-epidérmico respecto al estudio previo.

Impresión:
Estudio sin evidencias de diseminación torácica de primario conocido. Resto del estudio sin cambios significativos.